Informe de TC de tórax

Hallazgos:
Árbol tráqueo-bronquial principal permeable. Persisten signos de enfermedad pulmonar intersticial con engrosamiento septal interlobulillar, bronquiectasias por tracción y panal, sin gradiente apicobasal. Enfisema paraseptal de predominio en lóbulos superiores. No se observa derrame pleural. Grandes vasos mediastínicos de trayecto y calibre normal. Ateromatosis aortica. Adenopatía aortopulmonar de 11mm, sin cambios. Corazón de tamaño normal. Ateromatosis de arterias coronarias. Cambios degenerativos de la columna dorsal. Esteatosis hepática.

Impresión:
Enfermedad pulmonar difusa con elementos de fibrosis asociado a enfisema, sin cambios significativos. Adenopatía mediastínica sin cambios.